INFORME DE TC DE TÓRAX

HALLAZGOS:
Árbol tráqueo-bronquial principal permeable. No se observa imágenes de condensación. Pequeños nódulos sólidos menores de 3 mm en lóbulos superiores, benignos. Superficies pleurales y pericárdicas sin alteraciones. Linfonodos mediastínicos sin variaciones. Corazón de tamaño normal. Grandes vasos mediastínicos de calibre y trayecto conservado. Tejido tímico en mediastino anterior sin variaciones significativas. No se observa lesiones óseas destructivas del esqueleto torácico.

IMPRESIÓN:
Examen sin hallazgos sugerentes de diseminación de su enfermedad.